Hallazgos: Árbol tráqueo-bronquial principal permeable. Bronquiectasias por tracción bilaterales con predominio las bases donde se asocian a imágenes de panalización y escaso vidrio esmerilado. algo más acentuado a derecha. No se visualizan focos de condensación ni nódulos pulmonares de aspecto sospechoso Grandes vasos mediastínicos de trayecto y calibre normal. Tronco de la arteria pulmonar mide 26 mm. Ateromatosis cálcica de la aorta, troncos supraaórticos y de arterias coronarias Corazón de tamaño normal. No se observa derrame pericárdico No se observa derrame pleural. No se observa linfonodos mediastínicos aumentados de tamaño. Marcapasos bicameral con electrodos proyectados a aurícula derecha VI. Esqueleto torácico sin lesiones infiltrativas
Impresión: Enfermedad pulmonar intersticial de aspecto crónico con elementos de fibrosis que impresiona patrón tipo UIP. Ateromatosis cálcica de la aorta, de troncos supraaórticos y arterias coronarias.